TC de tórax

Hallazgos:
Traquea y vía aerea central permeables, secreciones en el lumen traqueal, no obstructivas. Focos de condensación en ambos lóbulos inferiores y en el segmento apicoposterior del LSI, asociados a abundantes nódulos agrupado, con leve engrosamiento septal y de cisuras interlobulares. No hay lesiones pulmonares cavitadas ni masas propiamente tal. Leve derrame pleural bilateral. Vasos mediastínicos de calibre conservado. La arteria pulmonar mide 28 mm, la aorta ascendente 36 mm y la descendente 27 mm. Ateromatosis aórtica. Adenopatías mediastínicas de hasta 12 mm de diámetro menor, conglomerado de adenopatías subcarinal. De 17 mm, Adenopatias hiliares bilaterales. Corazón levemente aumentado de tamaño. Pericardio sin alteraciones. Sonda enteral avanzada a abdomen. Nódulos tiroideos izquierdos de hasta 5 mm. Estructura ósea sin hallazgos significativos.

Impresión:
Focos de condensación, asociados a nódulos bilaterales, el diagnóstico diferencial incluye neumonia multifocal o menos probable neoplasia de patrón lepidico. Adenopatías mediastínicas e hiliares. Derrame pleural bilateral. Nodulos tiroideos. Ateromatosis aórtica.